Informe de TC de tórax
Descripción de hallazgos: Artefacto de movimiento. Adecuado contraste de arteria pulmonar y ramas principales. Defectos de llene que comprometen las ramas arteriales de todos los segmentos pulmonares en forma bilateral compatibles con trombos, con extensión a ramas subsegmentarias. El tronco de la arteria pulmonar mide aproximadamente 26 mm. Leve aumento de tamaño de cámaras cardiacas derechas, con una relación VD -VI mayor a 1. Calcificaciones en arterias coronarias. Aorta torácica de calibre conservado, con algunas placas de ateroma parietales parcialmente calcificadas. Marcada elongación de los troncos supraaórticos. Linfonodos mediastínicos de tamaño normal. Linfonodo hiliar derecho de 7 mm. Vía aérea principal permeable. No se observa imágenes de condensación. Atelectasias subsegmentarias en lóbulo medio, língula y lóbulos inferiores. No se observa derrame pleural ni neumotórax. Pequeña hernia hiatal por deslizamiento.
Impresión: Tromboembolismo pulmonar bilateral multisegmentario. Aumento de tamaño de cavidades derechas. Ateromatosis cálcica aórtica, de arterias coronarias y elongación de troncos supraaórticos.